TC de tórax
Hallazgos: Se logra adecuado contraste a nivel de arteria pulmonar y ramas segmentarias. Arteria pulmonar a nivel de la bifurcación de calibre normal. Con respecto a examen previo del 13-11-2013 se observa persistencia de un defecto de llene en la arteria para el segmento basal medial izquierdo y en la rama principal de la arteria pulmonar derecha, este ultimo ha disminuido de tamaño y extensión. Resto de las arterias comprometidas ya se observan permeables. Cámaras cardiacas de tamaño normal, sin desviación de septo y con relación VD/VI menor a 1. Árbol tráqueo-bronquial principal permeable. Grandes vasos mediastínicos de trayecto y calibre normal. Ya no se observa derrame pleural derecho. Han disminuido las condensaciones de base pleural descritas en examen previo. En particular se observa la descrita en segmento superior del lóbulo inferior derecho, la cual se ha cavitado, ahora de 14 mm. No se observa linfonodos mediastínicos aumentados de tamaño. Adenopatía hiliar derecha.
Impresión: Control de tromboembolismo persistiendo trombo en rama principal de la arteria pulmonar derecha que ha disminuido de tamaño y en arteria para el segmento basal medial izquierdo. Disminución de las condensaciones descritas en examen previo, una de ellas se ha cavitado. Desaparición de derrame derecho.